TC de tórax
Hallazgos: Aneurisma de la aorta descendente torácica distal, de curso tortuoso, parcialmente trombosado, con superficie luminal irregular. Presenta un diámetro máximo de 54 x 46 mm y longitud aproximada de 105 mm. También se observa dilatación sacular del arco aórtico, en relación con placa de ateroma hipodensa ulcerada, de aproximadamente 8 mm de profundidad, a este nivel la aorta mide 35 x 29 mm. No se observa flap de disección ni cambios inflamatorios perivasculares. Placas ateromatosas parcialmente calcificadas de la aorta torácica, con una úlcera penetrante del arco aórtico de 9 mm de profundidad, sin hematoma periaórtico adyacente. Medidas aorticas: Anillo valvular aórtico: 26 x 19 mm. Porción sinusal: 29 x 34 x 35 mm Unión sinotubular: 32 x 33 mm Aorta ascendente proximal: 35 x 36 mm Aorta ascendente distal: 35 x 34 mm Arco aórtico: 29 x 27 mm Istmo: 30 x 29 mm Aorta descendente supraaneurismática: 28 x 28 mm Tronco de la arteria pulmonar de 26 mm de diámetro. Algunas colaterales venosas en la pared torácica anterosuperior. Corazón de tamaño normal. Ateromatosis coronaria. Linfonodos mediastínicos de tamaño normal. Superficies pleurales y pericardio sin alteraciones. Árbol traqueo-bronquial principal permeable. No se observa imagen de condensación. Nódulo pulmonar de 5 mm en el segmento anterior del lóbulo superior izquierdo (imagen 112) . Atelectasias en banda crónicas adyacentes a la aorta ascendente. Esqueleto torácico sin lesiones traumáticas ni destructivas. Cambio degenerativo de la columna dorsal.
Impresión: Aneurisma de aorta torácica descendente y del arco aórtico, según lo descrito. Úlcera penetrante no complicada en el arco aórtico. Ateromatosis coronaria. Nódulo pulmonar lóbulo superior izquierdo, de naturaleza indeterminada.